Antecedentes clínicos: Examen preoperatorio.
Descripción de hallazgos: Vía aérea permeable. Leve engrosamiento de paredes bronquiales. Secreciones bronquiales. Leve enfisema pulmonar de predominio paraseptal. No se observan focos de condensación o nódulos mayores de 5 mm. Bandas atelectásicas posteriores bilaterales. No se observa derrame pleural. Placas de calcio en el cayado y aorta descendente. Leve dilatación de aorta descendente, en el tercio medio mide 33 mm. La aorta descendente proximal mide 30 mm. Calcificaciones en arterias coronarias. Arteria pulmonar de calibre conservado. Corazón de tamaño normal. Calcificaciones en la válvula aórtica. El VD se ubica 20 mm del cuerpo esternal. Linfonodos mediastínicos e hiliares de tamaño normal. Esófago de grosor conservado. Estructura ósea sin lesiones.
Impresión diagnóstica: Leve enfisema pulmonar. Aterosclerosis aórtica y coronaria. Aneurisma de aorta descendente. Valvulopatía aórtica.